Informe de TC de tórax

Hallazgos:
Árbol traqueo-bronquial principal permeable. Opacidades pleuro-pulmonares apicales de aspecto secuelar. No se observa imágenes de condensación. Pequeños nódulos pulmonares de 2 mm, del segmento anterior de lóbulo superior izquierdo (serie 1, imagen 150) y el segmento medial del lóbulo medio (imagen 188). Escaso retículo subpleural y engrosamiento septal en lóbulo medio, língula y lóbulos inferiores. No se observa panal. No se observa derrame pleural ni pericárdico. Corazón de tamaño normal. Gruesas placas de ateroma parcialmente aórticas, de mayor cuantía a nivel del arco y coronarias. No se observa linfonodos mediastínicos mayores a 10 mm. Esqueleto torácico sin lesiones traumáticas ni infiltrativas. Clips quirúrgicos en lecho vesicular. Quistes renales bilaterales corticales y parapiélicos de hasta 60 mm, de aspecto simple.

Impresión:
Pequeños nódulos pulmonares de naturaleza indeterminada. Mínimos cambios fibróticos pulmonares. Ateromatosis aorto-coronaria.